TC DE TÓRAX

HALLAZGOS:
Artefacto de movimiento que limita parcialmente el estudio. Vía aérea principal permeable. Engrosamiento de las paredes bronquiales. Leve engrosamiento septal biapical y bibasal. Pequeñas opacidades en vidrio esmerilado en la periferia del segmento posterior del LSD, y en menor medida, apicoposterior izquierdo, que correspondían a focos de condensación en estudio previo. Atelectasia parcial de la língula. Bandas atelectásicas bibasales. Tenue vidrio y retículo posterior en lóbulos inferiores, hipoventilatorio. No se observa focos de condensación ni nódulos sospechosos en el parénquima evaluable. Quistes aéreos izquierdos de 26 y 9 mm, el de mayor tamaño sin cambios, el otro no era visible. Trazas de enfisema centroacinar. Leve derrame pleural bilateral, mayor a izquierda, de menor cuantía. Cardiomegalia, de predominio derecho. Moderado derrame pericárdico, de menor cuantía. Calcificaciones coronarias. Tronco de la arteria pulmonar mide 31 mm, sin cambios. Aorta y vasos supraaórticos elongados y tortuosos, con placas de ateroma calcificadas en su pared. No se observa adenopatías mediastínicas. Nódulo tiroideo derecho de 21 mm heterogéneo, sin cambios. Hernias de Bochdalek sin signos de complicación. Disminución del edema difuso del subcutáneo. No se observa lesiones óseas de aspecto agresivo. Cambios degenerativos multisegmentarios de columna dorsal con leve disminución de altura de T8 -T10. Hemangioma del cuerpo vertebral T2. Secuelas de fracturas costales derechas.

IMPRESIÓN:
Disminución de extensión y densidad de los pequeños focos de condensación del LSD. Signos congestivos y leve derrame pleural bilateral, de menor cuantía. Moderado derrame pericárdico, de menor cuantía. Cardiomegalia de predominio derecho y dilatación del tronco de la arteria pulmonar sin cambios. Reexpansión parcial de la língula y de las atelectasias subsegmentarias bibasales. Edema difuso del tejido celular subcutáneo, de menor magnitud. Resto sin cambios significativos que consignar.